Informe de TC de tórax
Hallazgos: Árbol traqueo-bronquial principal permeable. Pulmones hipoinsuflados, sin imágenes de condensación. Nódulo de 6 mm en el segmento lateral del lóbulo medio y paracisural de 5 mm en el segmento superior de LID. Superficies pleurales y pericardio sin alteraciones. Corazón de tamaño normal. Grandes vasos mediastínicos de trayecto y calibre normales. Linfonodos mediastínicos e hiliares de tamaño conservado. Circulación venosa colateral periesofágica a nivel del tercio distal del esófago. Nódulo tiroideo derecho de 12 mm. Esqueleto torácico sin alteraciones significativas. Nódulo mamario izquierdo de 26 mm, con calcificación puntiforme en su interior. Adenopatía axilar derecha de 17 mm.
Impresión: Nódulo mamario izquierdo. Se sugiere estudio dirigido. Adenopatía axilar derecha. Pequeños nódulos pulmonares de naturaleza indeterminada. Circulación venosa colateral periesofágica. Nódulo tiroideo derecho.